Descripción de hallazgos:
Árbol traqueo bronquial principal permeable. Pequeñas opacidades nodulares agrupadas en el segmento superior del lóbulo inferior derecho. Parénquima pulmonar sin imágenes de condensación. Pequeño nódulo calcificado de 3 mm en el segmento basal lateral del lóbulo inferior derecho, benigno. Mínimo enfisema centrolobulillar hacia segmentos superiores en ambos pulmones. Tenues bandas atelectásicas subsegmentarias bibasales. Corazón de tamaño normal. No se observa derrame pericárdico. Grandes vasos mediastínicos son de trayecto y calibre normales. Placas de ateroma parietales de predominio hipodenso aórticas y en troncos supraaórticos. No se observa linfonodos mediastínicos aumentados de tamaño. No se observa derrame pleural. Material quirúrgico de esternotomía con suturas metálicas continuas y algunos clips en el mediastino. Esqueleto torácico sin evidencias de lesiones óseas destructivas. Algunos cambios degenerativos de la columna dorsal.

Impresión diagnóstica:
Examen sin evidencias de diseminación intratorácica de primario conocido. Pequeños nódulos en el lóbulo inferior derecho, que pudieran corresponder a focos de impactación mucosa. Mínimo enfisema pulmonar. Ateromatosis aórtica y de troncos supraaórticos.